Antecedentes: Neoplasia de la vaina periférica (Schwannoma maligno) de la región paravertebral izquierda operado. Radioterapia. Nódulo basal derecho visualizado en tomografía de febrero de 2019. Control.
Descripción de hallazgos: Tráquea y bronquios permeables. La lesión nodular basal derecha ha aumentado significativamente de tamaño, medía 18 mm y mide 41 mm en este control. Es ovalada, contacta con la superficie pleural posterior y diafragmática, presenta baja densidad central y captación de contraste en la periferia. En el resto del parénquima no se observan nódulos. Ocupación del espacio aéreo alargado, con broncograma, contactando la superficie pleural medial en el hemitórax izquierdo compatible con cambios actínicos. Clips quirúrgicos en la región dorsal paravertebral izquierda. No se observan las masas o colecciones. Leve irregularidad cortical de la cabeza de la cuarta y la quinta costilla izquierda. Corazón y grandes vasos de aspecto tomográfico normal. Linfonodos hiliares y mediastínicos normales. Estructura ósea sin lesiones.
Impresión: Aumento significativo de tamaño del nódulo pulmonar basal derecho, sospechoso de una lesión secundaria. Cambios quirúrgicos y post actínicos en la región dorsal paravertebral izquierda.